TC de tórax

Hallazgos:
Traquea y bronquios permeables y de calibre normal. Granulomas calcificados en ambos pulmones. Se observaron nódulos no calcificados en los siguientes segmentos: · Apical del lóbulo superior derecho: 3 mm. · Apico posterior del lóbulo superior izquierdo: 4 mm. · Basal lateral del lóbulo inferior izquierdo: 3 mm. Leve enfisema centrolobulillar y paraseptal en los lóbulos superiores. Grandes vasos de configuración normal. La aorta ascendente mide 34 mm y la descendente 28 mm. El tronco de la arteria pulmonar principal mide 27 mm. Corazón de tamaño normal. Linfonodos mediastínicos sin alteraciones. Placas de ateromas calcificadas en aorta. Pericardio normal. Calcificaciones en el lóbulo tiroideo derecho y pequeño quiste tiroideo izquierdo.

Impresión:
Pequeños nódulos pulmonares de naturaleza indeterminada. Enfisema pulmonar leve. Arterioesclerosis aórtica.